TC de tórax

Hallazgos:
Árbol tráqueo-bronquial principal permeable. Pequeños diverticulos traqueobronquiales. Grandes vasos mediastínicos de trayecto y calibre normal .La arteria pulmonar mide 23 mm y la aorta ascendente 32 mm. Enfermedad pulmonar difusa caracterizada por importante panalización de distribución periférica, asociado a engrosamiento del intersticio intralobulillar, disminución de volumen y bronquiectasias de tracción de predominio basal. Opacidades periféricas de relleno alveolar parcheadas de predominio en lóbulos superiores. Bulas apicales derechas. No se observa derrame pleural. No se observa linfonodos mediastínicos aumentados de tamaño. Corazón levemente aumentado de tamaño. Engrosamiento periesofagico distal, probablemente debido a varices esofágicas. En cortes abdominales se identifica Vesícula con múltiples cálculos, y signos de daño hepático crónico e hipertensión portal.

Impresión:
Fibrosis pulmonar de patrón UIP. Signos de daño hepático crónico e hipertensión portal. Colelitiasis.